Descripción de hallazgos:
Árbol traqueo-bronquial principal permeable. No se observa focos de condensación ni nódulos sospechosos. Finas bandas atelectásica bibasales. Superficies pleurales y pericárdica sin alteraciones. Corazón de tamaño normal. Grandes vasos mediastínicos de trayecto y calibre normal. No se aprecian adenopatías mediastínicas. En el esqueleto torácico no se observa lesiones traumáticas ni destructivas. Reservorio de quimioterapia en la región pectoral derecha con extremo distal en vena cava superior. Nódulo tiroideo derecho de 12 mm.

Impresión diagnóstica:
Examen sin evidencias de diseminación intratorácica de primario conocido. Nódulo tiroideo derecho sin cambios.